Descripción de hallazgos:
Tráquea y bronquios principales permeables. Nódulos traqueales de hasta 6 mm. No se observan focos de condensación. Numerosos nódulos pulmonares de hasta 22 mm distribuidos al azar, asociado a engrosamiento intersticial de patrón perilinfático bilateral. Re expansión parcial del lóbulo inferior izquierdo, persistiendo algunas atelectasias subsegmentarias bibasales. Mínimo derrame pleural izquierdo. Catéter tipo pig tail que ingresa por costado izquierdo con extremo distal en receso costofrénico, sin acodaduras ni colecciones en su trayecto. Leve derrame pleural derecho sin cambios significativos. Moderado derrame pericárdico de leve mayor cuantía en relación a estudio previo, leve engrosamiento pericárdico. Grandes vasos mediastínicos de calibre normal. Leve ateromatosis aórtica y de ramas supra aórticas. Linfonodos mediastínicos de hasta 13 mm. Lesión osteolítica mal delimitada del 11º arco costal posterior izquierdo asociado a rasgo de fractura con aspecto de implante.

Impresión:
Nódulos traqueales. Persiste derrame pleural izquierdo actualmente de mínima cuantía. Leve derrame pleural derecho sin cambios. Múltiples nódulos pulmonares bilaterales de aspecto metastásico, con linfangitis carcinomatosa bilateral y adenopatías mediastínicas. Derrame pericárdico moderado, de leve mayor cuantía en relación a estudio previo. Implante óseo costal.